INFORME DE TC DE TÓRAX
HALLAZGOS: Tráquea y bronquios permeables. Los nódulos pulmonares visualizados en estudio previo no presentan cambios. El mayor de ellos se ubica en el lóbulo superior izquierdo, mide 9 mm. No han aparecido otros nódulos. Persisten las opacidades lineales que corresponder a bandas atelectásicas-cicatriciales, sin variaciones. No se observan focos de condensación. No se observa derrame pleural. Engrosamiento del hemidiafragma derecho sin cambios. Grandes vasos mediastínicos y corazón sin cambios. Las adenopatías se observan de leve mayor tamaño que en estudio anterior. Por ejemplo: una adenopatía hiliar derecha que medía 13 mm actualmente mide 16 mm; una paratraqueal de 15 mm, mide 18 mm. No se observan lesiones óseas destructivas.
IMPRESIÓN DIAGNÓSTICA: Nódulos pulmonares sin cambios al comparar con estudio anterior. Leve aumento de tamaño de las adenopatías mediastínicas.